TC de tórax
Descripción de hallazgos: Vía aérea central permeable. Escasas secreciones en el bronquio fuente derecho. Impactaciones mucosas en la vía aérea distal de los lóbulos inferiores. Opacidades parcheadas con atenuación en vidrio esmerilado peribroncovasculares en el segmento posterior del lóbulo superior derecho, segmento medial del lóbulo medio y língula. Micronódulos centrolobulillares en vidrio esmerilado, algunos con disposición en "árbol en brote" de predominio en el lóbulo inferior derecho. Atelectasias - condensación segmentarias bibasales. Nódulo poligonal subpleural de 5 mm en segmento lateral del lóbulo inferior izquierdo (imagen 218), con aspecto de linfonodo intrapulmonar. Nódulo calcificado de 5 mm en el segmento anterior de lóbulo superior derecho, benigno. Trazas de enfisema centrolobulillar. Corazón de tamaño normal. Ateromatosis calcificada de vasos coronarios. No se identifica derrame pericárdico. Líquido pleural laminar a derecha. Dilatación de la aorta en el arco distal hasta 39 mm y descendente supradiafragmática hasta 38 mm. Calcificaciones en región sinusal, arco aórtico y el aorta descendente. Restantes grandes vasos de calibre y trayecto conservados. No se identifica adenopatías mediastínicas. Esqueleto sin lesiones infiltrativas. Leve disminución de altura del cuerpo vertebral T8. Lesión focal hepática hipodensa de 13 mm, de aspecto quístico.
Impresión: Signos de bronquiolitis en el lóbulo inferior derecho, opacidades en vidrio esmerilado bilaterales y focos de condensación - atelectasia bibasales, de aspecto inflamatorio - infeccioso. Ateromatosis calcificada aórtica y de vasos coronarios, con aneurismas de arco distal y aorta descendente. Derrame pleural laminar derecho.